TC de tórax

Hallazgos:
Árbol tráqueo-bronquial principal permeable. Imagen de relleno alveolar periférica con base pleural en segmento basal lateral de lóbulo inferior derecho concordante con de infarto pulmonar visto en examen previo, actualmente presenta menor tamaño. Opacidades nodulares mal delimitadas y en vidrio esmerilado bronquiolocentricas y algunas periféricas de predominio en lóbulos inferiores. Opacidades reticulares bibasales periféricas, con algunas bronquiectasias por tracción, lo que no se modificó al adquirir en prono. No se observa derrame pleural. No se observa linfonodos mediastínicos aumentados de tamaño. Grandes vasos mediastínicos de trayecto y calibre normal. Corazón de tamaño normal. Esteatosis hepatica.

Impresión:
Signos de enfermedad pulmonar difusa inicial con elementos de fibrosis, el patrón inconsistente con UIP. Las opacidades nodulares bronquilocéntricas y periféricas pueden estar en contexto de enfermedad pulmonar difusa, sugerentes de focos de neumonia en organización o bronquiolitis folicular. Signos de infarto pulmonar antiguo en evolución en lóbulo inferior derecho. Esteatosis hepática.